INFORME DE TC DE TÓRAX

DESCRIPCIÓN DE HALLAZGOS:
Árbol tráqueo-bronquial principal permeable. Grandes vasos mediastínicos de trayecto y calibre normal. Pulmones bien insuflados, sin imágenes de condensación. Disminución de tamaño del nódulo del segmento basal anteromedial del LII, mide 3 mm (medía 5 mm). No se observa derrame pleural. No se observa linfonodos mediastínicos aumentados de tamaño. Corazón de tamaño normal. Catéter de quimioterapia con extremo distal en vena cava superior.

IMPRESIÓN DIAGNÓSTICA:
Nódulo pulmonar basal izquierdo, de naturaleza indeterminada, de menor tamaño que en examen de junio del 2012.